Tomografía computada de tórax
Hallazgos: Artefacto de movimiento respiratorio, que degrada la calidad de la imagen. Buena opacificación de la arteria pulmonar y ramas principales. No se observan defectos de llene compatibles con trombos. Tronco de la arteria pulmonar dilatado, mide 31 mm de diámetro. También hay dilatación de sus ramas intraparenquimatosas centrales. El resto de los grandes vasos mediastínicos, son de calibre y trayecto conservados. Ateromatosis cálcica de la aorta y de troncos supraaórticos. Corazón aumentado de tamaño, con dilatación de la aurícula izquierda. Relación VD-VI menor a 1. No se observa derrame pericárdico. Calcificaciones ateromatosas de las arterias coronarias. Aumento de grosor de las paredes del ventrículo izquierdo. Prótesis valvular aórtica. Linfonodos mediastinicos paratraqueales inferiores de hasta 13 mm. No se observa derrame pleural. Zonas de engrosamiento pleural apical bilateral, con calcificaciones, asociadas a disminución de volumen, de aspecto residual. Árbol traqueo-bronquial principal permeable. Engrosamiento de las paredes bronquiales y bronquiectasias apicales bilaterales. Patrón de atenuación en mosaico del parénquima pulmonar bilateral. Leve engrosamiento septal bilateral. Nódulos calcificados bilaterales, el mayor de 12 mm en el segmento apical del LSD, benignos. Nódulos sólidos de hasta 5 mm en los segmentos anterior del LSD y apicoposterior del LSI. Enfisema centrolobulillar y paraseptal en lóbulos superiores, con bulas de hasta 17 mm. Dispositivo marcapasos situado en la pared torácica izquierda, con electrodos en aurícula y ventrículo derechos. Electrodos epipericárdicos. Alambres de cerclaje esternal continuos.
Impresión: Examen sin evidencias de tromboembolismo pulmonar. Algunos signos de hipertensión pulmonar y de edema intersticial pulmonar. Linfonodos mediastínicos levemente aumentados de tamaño. Patrón en mosaico bilateral, que puede estar dado por hipertensión pulmonar y/o enfermedad de la vía aérea. Enfisema pulmonar. Cardiomegalia. Ateromatosis cálcica de la aorta, troncos supraaórticos y de las arterias coronarias.